Informe de TC de tórax
Antecedentes clínicos: Estudio pre operatorio de valvulopatía. Aneurisma versus masa mediastínica. No se cuenta con tomografías previas.
Hallazgos: Vía aerea principal permeable. Bronquiectasias cilíndricas en los lóbulos inferiores, mayores a izquierda. No se observa imágenes de condensación ni nódulos pulmonares mayores 5 mm de diámetro. Dudoso retículo subpleural basal bilateral. Atelectasias en banda en los lóbulos inferiores. Tenue patrón de atenuación en mosaico en el lóbulo superior derecho. Masa sólida mediastínica prevascular derecha, de contornos bien delimitados, mide aproximadamente 10 x 7 x 7 cm, posee una calcificación gruesa 5 mm y un área estrellada de menor densidad central, realza en forma homogénea con el medio de contraste, contacta la aorta ascendente, la vena cava superior, la orejuela derecha y la pared torácica anterior, con fino plano de clivaje adiposo con estas estructuras. Múltiples linfonodos mediastínicos, el mayor de hasta 10 mm a nivel prevascular. Linfonodo de 5 mm en la cadena mamaria interna derecha. Corazón de tamaño aumentado, por dilatación de las aurículas y del VI. Válvula aórtica protésica. No se observa derrame pericárdico. Calcificación pericárdica fina en la región apical del VI. No se observa derrame pleural. El tronco de la arteria pulmonar es de 33 mm de diámetro, está permeable, sin trombos en sus ramas principales. Aorta sin dilatación patológica, permeable, sin flap de disección ni hematoma intramural, con placas de ateroma calcificadas parietales y una placa no calcificada pequeña que protruye hacia el lumen en la aorta descendente a nivel de la arteria pulmonar izquierda. Orígenes de los troncos supraaórticos, tronco celíaco, arteria mesentérica superior y arterias renales permeables y de calibre conservado. Cambios quirúrgicos en la aorta ascendente. Leve dilatación de arterias bronquiales hasta 3 mm. Glándula tiroides aumentada de tamaño. No se observa lesiones óseas traumáticas ni destructivas en esqueleto torácico. Alambres esternotomía continuos. Estrecho contacto entre la tabla interna del cuerpo esternal distal y el pericardio. Focos de adelgazamiento bilaterales del parénquima renal, de aspecto cicatricial.
Impresión: Masa mediastínica anterior sólida de aspecto neoplásico, según lo descrito. Bronquiectasias bilaterales. Dilatación de la arteria pulmonar. Ateromatosis aórtica. Bocio difuso.